Antecedentes clínicos: Compromiso de estado general. Nódulo pulmonar inespecífico.
Descripción de hallazgos: Tráquea y bronquios permeables, de calibre conservado. Persiste un nódulo de 3 mm en el lóbulo medio, sin cambios. Persiste también la opacidad nodular en el segmento anterior del lóbulo inferior derecho, sin variaciones. No se observan focos de condensación. Superficies pleurales normales, sin derrame. Aorta torácica y arteria pulmonar de calibre conservado. Corazón de tamaño normal. No se observan adenopatías hiliares o mediastínicas.
Impresión diagnóstica: Pequeños nódulos pulmonares derechos sin cambios, benignos.